Informe de TC de tórax

Hallazgos:
Tráquea y bronquios principales permeables. Pulmones adecuadamente insuflados. No se observan focos de condensación. Imágenes nodulares en relación a cisura menor, cisura mayor izquierda y subpleural del lóbulo inferior izquierdo, menores de 5 mm, posiblemente linfonodos. No se observan imágenes nodulares pulmonares sospechosas. Pleura y pericardio impresionan normales. Corazón de tamaño normal. Grandes vasos mediastínicos de trayecto y calibre conservado. Persisten algunos linfonodos prevasculares, cervical inferior izquierdo y axilares de similar aspecto y tamaño en relación a tomografía computada previa del mes de Mayo. Han disminuido significativamente de tamaño los linfonodos de la cadena mamaria interna derecha y retrocrurales derechos, que actualmente son de tamaño normal. Han aparecido algunos linfonodos hiliares bilaterales de hasta 6 mm. Esqueleto torácico sin lesiones infiltrativas ni traumáticas. Pequeña hernia de Bochdalek izquierda con contenido adiposo.

Impresión:
Linfonodos hiliares bilaterales de reciente aparición, inespecíficos. Disminución de tamaño de linfonodos mamario interno y retrocrurales derechos. Resto sin cambios significativos en relación a estudio tomográfico previo.